Hallazgos: Vía aérea principal permeable. No se identifica foco de condensación ni nódulos sospechosos. Tenues opacidades reticulares bibasales, posiblemente contexto posicional. No se reconoce de derrame pleural. Corazón de tamaño normal. No se observa derrame pericárdico. Grandes vasos mediastínicos de calibre conservados. Arteria subclavia derecha aberrante de curso posterior al esófago, como variante anatómica. No se reconoce adenopatías mediastínicas. Esqueleto sin lesiones traumáticas ni destructivas evidentes. Imagen sugerente de hemangioma en el cuerpo vertebral L1.
Impresión: TC de tórax sin evidencia lesión traumática.